TC de tórax

Hallazgos:
Árbol traqueo-bronquial principal permeable. Segmentos basales de ambos lóbulos inferiores hipoventilados. No se observan imágenes de condensación ni nódulos sospechosos. Derrame pleural bilateral laminar. No se observa derrame pericárdico. Corazón de tamaño normal. Grandes vasos mediastínicos de trayecto y calibre normales. No se observan linfonodos mediastínicos aumentados de tamaño. Fractura del arco anterior de la 5ta y 6ta costillas izquierdas, levemente desplazadas.

Impresión:
Fractura del arco anterior de la 5ta y 6ta costillas izquierdas, levemente desplazadas. Derrame pleural bilateral laminar.